Informe de TC de tórax

Hallazgos:
Se compara con TC de septiembre del 2010. Las opacidades de relleno alveolar del LSD y LII prácticamente han desaparecido, persistiendo solo dos pequeños focos paracisurales en el LSD. Extensas áreas de enfisema centrolobulillar en ambos lóbulos superiores, predominantemente en el izquierdo. Tubo de traqueostomía a 4,8 cm de la carina. Atelectasia global del lóbulo medio y subsegmentaria anterior del lóbulo superior derecho. No se identifica derrame pleural. Corazón de tamaño normal. No se observa derrame pericárdico. Grandes vasos mediastínicos permeables y de calibre conservado. No se observan linfonodos mediastínicos mayores de 10 mm de diámetro.

Impresión:
Resolución de los focos de condensación previos. Atelectasia del lóbulo medio y del segmento anterior del lóbulo superior izquierdo. Enfisema pulmonar.